TC de tórax
Descripción de hallazgos: Árbol tráqueo-bronquial principal permeable. Pulmones sin imágenes de condensación. Nódulo sólido de 4 mm en el segmento basal posterior del lóbulo inferior derecho, sin cambios significativos respecto a examen del año 2012. No se aprecian otros nódulos sospechosos. No se observa derrame pleural ni neumotórax. No se observa linfonodos mediastínicos aumentados de tamaño. Corazón de tamaño normal. Grandes vasos mediastínicos de trayecto y calibre normal. Imágenes hipodensas en el parénquima hepático, sin cambios significativos.
Impresión: Nódulo sólido en el LID, estable desde 2012 y por lo tanto de comportamiento benigno.